Informe de TC de tórax
Descripción de hallazgos: Tubo endotraqueal con extremo distal ubicado a 2 cm de la carina. Catéter venoso central con extremo distal en vena cava superior. Árbol tráqueo-bronquial principal permeable. Grandes vasos mediastínicos de trayecto y calibre normal. Ateromatosis cálcica de las arterias coronarias y del arco aórtico. Pulmones regularmente insuflados, se observan focos de condensación en segmentos basales posteriores bilaterales, con leve predominio derecho. Bandas de aspecto atelectásico subsegmentarias basales bilaterales. Leve derrame pleural laminar bilateral de mayor cuantía a derecha. Linfonodos pretraqueales y paratraqueales izquierdos de hasta 12 mm con calcificaciones en su interior, inespecíficos. Corazón aumentado de tamaño. No se observa derrame pericárdico. Incidentalmente se observa nódulo tiroideo en lóbulo izquierdo.
Impresión: Focos de condensación basales posteriores bilaterales con leve predominio derecho. Leve derrame pleural laminar bilateral de mayor cuantía a derecha. Bandas de aspecto atelectásico subsegmentarias basales bilaterales. Ateromatosis cálcica de arterias de arterias coronarias y arco aórtico.